INFORME DE TC DE TÓRAX
HALLAZGOS: Tráquea y bronquios principales permeables. Aumento de grosor de las paredes bronquiales. Bronquiectasias bilaterales con mayor compromiso del lóbulo superior derecho, con numerosas imágenes de impactación mucosa centrolobulillar y varias imágenes nodulares periféricas con su lumen parcial o completamente ocupado por material denso, comunicadas con la vía aérea. Esto se asocia a áreas de parénquima de menor densidad y escasos elementos vasculares compatible con fenómenos de bronquiolitis constrictiva. No se observan cambios con respecto a examen previo Opacidades lineales, de aspecto cicatricial en el lóbulo superior derecho. Corazón de tamaño normal. Grandes vasos mediastínicos de trayecto y calibre normales. Pequeña placa calcificada en aorta descendente y tronco arterial braquiocefálico derecho. No se observan linfonodos mediastínicos aumentados de tamaño. Moderada dilatación de esófago, con contenido en su lumen. Imágenes de litiasis en el lumen de la vesícula biliar.
IMPRESIÓN: Enfermedad la vía aérea segundo lo descrito, estable con respecto a examen previo del año 2015. Lesiones cicatriciales en el lóbulo superior derecho. Dilatación esofágica. Colelitiasis